TOMOGRAFÍA COMPUTADA DE TÓRAX

DESCRIPCIÓN DE HALLAZGOS:
Examen técnicamente adecuado, con buena opacificación de la arteria pulmonar y sus ramas. No se observan defectos de llene en el árbol arterial pulmonar compatibles con trombos. Tronco de la arteria pulmonar de 23 mm de diámetro. Cámaras cardiacas de tamaño conservado, con relación VD/VI < 1. Calcificaciones en vasos coronarios. Grandes vasos mediastínicos de calibre y trayecto normales. Placas hipodensas aórticas, identificando dos placas de aspecto polipoideo en arco y otra de menor tamaño en aorta descendente torácica. No se observan linfonodos mediastínicos aumentados de tamaño. Pericardio sin alteraciones. No se observa derrame pleural. Árbol traqueo-bronquial principal permeable. No se observan imágenes de condensación ni nódulos pulmonares mayores de 5 mm. Opacidades bibasales de aspecto atelectásico. Engrosamiento septal liso de predominio axial y bibasal, asociando tenues opacidades en vidrio esmerilado de distribución predominante peribroncovascular y hacia las bases pulmonares, como signos de edema pulmonar. Esqueleto torácico sin lesiones infiltrativas evidentes. Pequeña hernia hiatal por deslizamiento.

IMPRESIÓN:
Examen sin evidencias de tromboembolismo pulmonar. Signos de edema pulmonar. Ateromatosis aortocoronaria.